TC DE TÓRAX
DESCRIPCIÓN DE HALLAZGOS: Árbol tráqueo-bronquial principal permeable. El árbol arterial pulmonar está dilatado en la región central. En el lóbulo inferior derecho se observa un pequeño defecto de llene que puede corresponder a un TEP. Pulmones hipoinsuflados, sin imágenes de condensación. Múltiples atelectasias cicatriciales apicales bilateral asociados a dilatación bronquial. Nódulo pulmonar de 6 mm en el segmento basal lateral del LII Leve derrame bilateral. No se observa linfonodos mediastínicos aumentados de tamaño. Hernia hiatal por deslizamiento. La sonda enteral alcanza hasta la región torácica del estómago. Corazón de tamaño normal.
IMPRESIÓN: Hallazgo sospechoso de TEP segmentario. Arterias pulmonares aumentadas de calibre. Atelectasias cicatriciales apicales bilaterales. Derrame pleural leve bilateral. Nódulo pulmonar izquierdo de naturaleza indeterminada Hernia hiatal por deslizamiento.